TC de tórax

Hallazgos:
Vía aérea principal permeable, con secreciones en la tráquea. No se observa focos de condensación ni nódulos pulmonares de carácter sospechoso. Atelectasias segmentarias en los lóbulos inferiores. Leve derrame pleural bilateral, sin cambios. Venas yugulares internas y subclavias permeables, así como las venas braquiocefálicas. Trombosis crónica del segmento cardíaco de la vena cava superior, caudal al cayado de la vena ácigos, en una extensión de aproximadamente 22 mm, con numerosas colaterales en el mediastino y la pared torácica. Vena ácigos y su cayado permeables, dilatadas debido al gran aporte de colaterales. Aorta torácica permeable de calibre normal, con placas de ateroma calcificadas parietales. Repermeabilización parcial del la rama lobar inferior izquierda de la arteria pulmonar, en este estudio no angiográfico. Corazón de tamaño normal. Calcificaciones coronarias. No se observa derrame pericárdico. No se observan linfonodos mediastínicos mayores de 10 mm. Sin lesiones óseas destructivas. Alteración difusa de la densidad ósea en contexto de enfermedad renal crónica. Secuelas de fracturas costales bilaterales.

Impresión diagnóstica:
Trombosis crónica de vena cava superior. Ateromatosis aortocoronaria. Leve derrame pleural bilateral.